INFORME DE TC DE TÓRAX

HALLAZGOS:
Estudio adquirido en espiración y artefacto de movimiento lo que limita la calidad del examen. Atelectasia completa del lóbulo inferior derecho con amputación de los bronquios para dichos segmento. Condensaciones-atelectasias en lóbulo medio y superior derecho e inferior izquierda. Múltiples nódulos bilaterales con distribución al azar, algunos de ellos cavitados, el mayor tamaño en el segmento anterior del lóbulo superior izquierdo, mide 21 mm (imagen 60) Severo derrame pleural derecho. No se identifica derrame pleural izquierdo. Pericardio sin alteraciones. Corazón de tamaño normal. Grandes vasos mediastínicos de trayecto y calibre normales. Extensa ateromatosis del arco aórtico, de la aorta descendente, de los vasos supraaórticos y de las arterias coronarias. Densidades subcarinales ¿linfonodos? Esqueleto torácico con múltiples lesiones escleròticas en plataformas vertebrales, en relación a defectos óseos en las plataformas. También se observa esclerosis de la articulación manubrioesternal y articulaciones esternoclaviculares, con defectos de aspecto erosivo en las superficies articulares. Nódulo con halo calcificado de 11 mm en el lóbulo tiroideo derecho. En las porciones visibles del hígado se identifican algunas lesiones focales hipodensas, la mayor de en el segmento VI de 25 mm.

IMPRESIÓN:
Atelectasia completa del lóbulo inferior derecho. La aparente amputación de los bronquios podría estar en contexto de lesión neoplásica, cuya caracterización es limitada por las condiciones del examen. Múltiples nódulos pulmonares bilaterales, algunos cavitados. Pueden estar en contexto de lesiones inflamatorias versus implantes secundarios. Condensaciones - atelectasias del lóbulo medio y superior derechos. Severo derrame pleural derecho. Extensa ateromatosis aórtica, de vasos supraaórticos y de arterias coronarias. Lesiones escleróticas en plataformas vertebrales dorsales, asociadas a defectos óseos de las plataformas. Pueden corresponder a nódulos de Schmorl con lesiones tipo Modic, impresiona menos probable que correspondan a lesiones secundarias. Controlar. Esclerosis y erosiones en articulaciones manubrioesternal y esternoclaviculares, considerar artropatía inflamatoria versus cambios degenerativos.